TOMOGRAFÍA COMPUTADA DE TÓRAX

DESCRIPCIÓN DE HALLAZGOS:
Árbol tráqueo-bronquial principal permeable. Pulmones bien insuflados, sin imágenes de condensación. Bandas atelectásicas bibasales. Nódulo de 5 mm en el segmento apical del lóbulo superior derecho. Nódulo de 3 mm en el segmento basal posterior del lóbulo inferior derecho. Nódulo de 3 mm en el segmento apicoposterior del lóbulo superior izquierdo. No se observa derrame pleural. Grandes vasos mediastínicos de trayecto y calibre normal. No se observa linfonodos mediastínicos aumentados de tamaño. Corazón de tamaño normal. Calcificaciones en el plano valvular mitral. No se observa lesiones óseas traumáticas ni destructivas en ventana ósea. Quiste renal izquierdo de 21 mm. Hernia hiatal por desplazamiento.

IMPRESIÓN:
Nódulos pulmonares bilaterales de naturaleza indeterminada. Quiste renal izquierdo. Hernia hiatal.